HALLAZGOS: Árbol traqueo-bronquial principal permeable, con leve engrosamiento difuso de la tráquea y paredes bronquiales. Enfisema centrolobulillar y paraseptal de predominio en ambos lóbulos superiores y áreas de retículo subpleural, también e predominio izquierdo. No se observan imágenes de condensación ni nódulos sospechosos. Superficies pleurales y pericardio sin alteraciones. No se observa derrame. Corazón de tamaño normal. Grandes vasos mediastínicos de trayecto y calibre normales. Ateromatosis mixta de aorta torácica, vasos supraaorticos y coronarias. No se observan linfonodos mediastínicos aumentados de tamaño. Esqueleto torácico sin lesiones traumáticas ni infiltrativas evidentes.
IMPRESIÓN: Examen sin evidencias de complicación traumática intratorácica. Leve enfisema pulmonar con áreas de retículo subpleural.